HALLAZGOS:
La aorta ascendente mide 3.5 cm de diámetro y no presenta calcificaciones. El arco aórtico es de calibre normal, y presenta extensas calcificaciones que miden hasta 2.5 cm. La aorta descendente es de calibre normal y se presenta moderadamente calcificada. Arteria pulmonar de calibre normal. Extensas calcificaciones de las arterias coronarias. Finas calcificaciones en el plano valvular aórtico y en anillo valvular mitral. El corazón de tamaño normal, no hay alteraciones pericárdicas. No se demuestra adenopatías mediastínicas. Tráquea y bronquios principales permeables. El parénquima pulmonar presenta un compromiso difuso, caracterizado por finas densidades reticulares intralobulillares de distribución cortical y en ambos lóbulos inferiores y una gruesa banda atelectásica que se revierte parcialmente en la posición prono, situada en la base pulmonar derecha. No hay derrame pleural. En los cortes que incluyen abdomen superior llama la atención la presencia de algunas calcificaciones del parénquima pancreático.

IMPRESIÓN:
Moderado ateromatosis calcificada de la aorta torácica, con compromiso fundamentalmente del arco y la porción descendente. Ateromatosis calcificada de las arterias coronarias. Fino patrón de compromiso pulmonar difuso, con elementos de fibrosis, sin patrón de UIP. Atelectasia basal derecha.